Descripción de hallazgos: Se obtiene contraste adecuado de la arteria pulmonar y sus ramas. El tronco de la arteria pulmonar se observa de calibre normal No se identifica defecto de llene sugerente de trombo. Acentuado enfisema pulmonar. Placa pleural calcificada en la cúpula frénica derecha. Sonda trans esofágica avanzada hasta estómago. Su extremo distal no es visible en este examen. Derrame pleural bilateral de leve cuantía. Aumento de grosor del intersticio axial en los lóbulos inferiores, particularmente a derecha ¿congestión pulmonar secundario a falla cardíaca?. Aumento de tamaño de las cámaras cardíacas derechas.
Impresión: Examen negativo para tromboembolismo pulmonar. Acentuado enfisema pulmonar. Derrame pleural bilateral de escasa cuantía.